Descripción de hallazgos: Examen técnicamente adecuado, con buena opacificación de la arteria pulmonar y sus ramas. No se observan defectos de llene en el árbol arterial pulmonar compatibles con trombos. Tronco de la arteria pulmonar de 27 mm de diámetro. Relación VD/VI < 1. Ambos valores en rango normal. Árbol traqueo-bronquial permeable. Pequeño divertículo de 3 mm en pared póstero-lateral de la tráquea. Patrón en mosaico que impresiona corresponder a obstrucción de la vía aérea distal. En el segmento apical derecho y en el segmento superior del lóbulo inferior derecho se identifican imágenes lineales densas de aspecto cicatricial y atelectásico, asociadas múltiples nódulos (más de 25) sólidos de hasta 10 mm (imagen 65). El foco de condensación basal derecho descrito en examen del 24 de diciembre ha desaparecido. Persiste foco de condensación atelectásica basal izquierdo. Derrame pleural leve a izquierda. Silueta cardiaca aumentada de tamaño. Defectos de llene en el ventrículo izquierdo de 19 y 10 mm, hipodenso y de contornos bien delimitados, adosados a la pared lateral y aparentemente entre las cuerdas tendineas. Leve cantidad de líquido pericárdico. Grandes vasos mediastínicos de calibre y trayecto normales. Sonda enteral transcurriendo por esófago con su extremo distal en segunda porción del duodeno. No se observan linfonodos mediastínicos aumentados de tamaño. Esqueleto torácico sin lesiones de aspecto agresivo.
Impresión: Examen sin evidencias de tromboembolismo pulmonar. Secuelas de TBC pulmonar a derecha. Signos de obstrucción de la vía aérea distal. Leve derrame pleural izquierdo leve y atelectasia asociada al derrame. Defectos de llene ventricular izquierdo, que con mayor probabilidad corresponden a trombos.